Informe de TC de tórax

Hallazgos:
Tráquea y bronquios principales permeables. Pulmones poco insuflados con engrosamiento de los septos interlobulillares e intersticio axial, de predominio en lóbulos inferiores, donde se asocia a pequeños focos de consolidación y opacidades lobulillares en vidrio esmerilado. Engrosamiento del plano de las cisuras. No observo derrames pleural ni pericárdico significativos. Corazón aumentado de tamaño, calcificación severa del anillo valvular mitral. Calcificación difusa severa de vasos coronarios. La aorta ascendente mide 36 mm, la aorta descendente 30 mm, arteria pulmonar 32 mm. Poliadenopatías paratraqueales no confluentes posiblemente reactivas.

Impresión:
Ateromatosis cálcica coronaria severa. Calcificación severa del anillo valvular mitral. Signos de edema pulmonar cardiogénico